HALLAZGOS:
Corazón y vasos del mediastino de calibre y configuración normal, sin evidencias de adenopatías mediastínicas. La aorta torácica de calibre normal. No hay evidencias de derrame pleural ni pericárdico. Vía aérea central permeable. Con respecto al estudio previo (año 2012), persiste una opacidad alargada en el lóbulo inferior derecho de 6 mm, que no ha cambiado. En el segmento basal posterior del lóbulo inferior izquierdo y en segmento lateral de este mismo lóbulo se ven tres nódulos, que no han variado al comparar con estudios previos disponibles y miden menos de 4 mm.

IMPRESIÓN:
Control de neoplasia, que muestra nódulos pulmonares de aspecto más probablemente benigno, y los que no han variado respecto a control previo disponible. No se observa nuevas lesiones torácicas.